TC DE TÓRAX

ANTECEDENTES:
NSIP. Se compara con examen de febrero de 2018.

HALLAZGOS:
Vía aérea principal permeable. No se observa focos de condensación ni nódulos de morfología sospechosa. Enfisema pulmonar paraseptal leve. Opacidades en vidrio esmerilado y retículo subpleural bilateral de predominio basal, con aisladas bronquiolectasias por tracción, sin panalización, de menor cuantía que en examen previo, p.ej., algunos de estos cambios en la língula se han resuelto. No se observa derrame pleural. Grandes vasos mediastínicos de calibre conservado. Calcificaciones parietales aórticas y en troncos supraaórticos. Corazón aumentado de tamaño. No se observa derrame pericárdico. Calcificaciones en arterias coronarias. Nódulo sólido mediastínico anterior de leve mayor tamaño, mide 12 x 19 mm y en examen previo medía 11 x 14 mm. Este nódulo no contacta el pericardio ni presenta cambios de atenuación del tejido adiposo circundante. Marcapasos en región pectoral izquierda, con extremos de electrodos en el tercio apical del VD y en el seno coronario. Sin lesiones óseas de carácter agresivo. Disminución de altura de cuerpos vertebrales cervical inferior y dorsales medios. Colelitiasis.

IMPRESIÓN DIAGNÓSTICA:
Enfermedad pulmonar intersticial leve de patrón indeterminado, de menor cuantía que en examen previo. Enfisema pulmonar. Aumento de tamaño de nódulo mediastínico anterior, puede corresponder a timoma o a adenopatía. Resto del estudio sin variaciones significativas.